HALLAZGOS:
Árbol traqueo-bronquial principal permeable. Numerosos nódulos pulmonares sólidos pequeños de distribución aleatoria, presentes en todos los lóbulos, que varían entre 1 y 5 mm, destaca otro en el segmento basal posterior del lóbulo inferior izquierdo de 7 mm (imagen 222, según informe anterior 8 mm). Además se observa un nódulo subsólido en el segmento apicoposterior del lóbulo superior izquierdo, de 7 mm (imagen 84). Quiste aéreo de pared fina en el segmento posterior del lóbulo superior derecho de 8 mm, inespecífico. No se observa focos de condensación. Superficies pleurales y pericárdica sin alteraciones. Corazón de tamaño conservado. Grandes vasos mediastínicos de trayecto y calibre normal. Mínima ateromatosis aórtica. No se observan linfonodos aumentados de tamaño. Esqueleto torácico sin lesiones de aspecto agresivo. Incurvación escoliótica en columna lumbar superior de convexidad derecha. Hernia hiatal con fondo gástrico ascendido al tórax.

IMPRESIÓN:
Nódulos pulmonares bilaterales compatibles con implantes secundarios, aparentemente con leve disminución del nódulo de mayor tamaño. Ateromatosis aórtica. Hernia hiatal.